DESCRIPCIÓN DE HALLAZGOS:
El foco de condensación del lóbulo superior izquierdo ha desaparecido completamente, así como la mayoría de los septos engrosados. Persisten algunas pequeñas áreas de atenuación en vidrio esmerilado en el segmento anterior de ambos lóbulos superiores. Las adenopatías mediastínicas aorto-pulmonares y paratraqueales inferiores izquierdas han disminuido de tamaño. Las estructuras vasculares mediastínicas no presentan alteraciones. Pequeño nodulo de 4 mm de diámetro en el segmento basal anteromedial del lobulo inferior izquierdo, sin cambios con respecto a examen previo. Cámaras cardíacas de tamaño normal. No observo derrame pleural. No observo derrame pericárdico. Se observa discreta dilatación cilíndrica de estructuras bronquiales segmentarias posteriores del lóbulo superior derecho y segmento anterior de este lóbulo.